Descripción de hallazgos:
Árbol traqueo-bronquial principal permeable. Campos pulmonares sin imágenes de condensación. Múltiples nódulos sólidos pulmonares bilaterales de distribución aleatoria, los cuales impresionan, en su gran mayoría, haber aumentado de tamaño en comparación con el último estudio. A modo de ejemplo un nódulo en el lóbulo superior derecho (imagen 63) que antes media 4 mm ahora mide 7 mm, otro nódulo (imagen 91) que antes medida 5 mm ahora mide 7 mm. En el lóbulo medio otro nódulo (imagen 165) que antes medía 5 mm ahora mide 8 mm. En el lóbulo inferior derecho un nódulo (imagen 172) que antes medida 6 mm ahora mide 10 mm. En el lóbulo superior izquierdo un nódulo (imagen 78) que antes medía unidad 6 mm ahora mide 8 mm. En el lóbulo inferior izquierdo un nódulo (imagen 152) que antes medía 8 mm ahora mide 10 mm. No se observan nódulos cavitados. No se observa derrame pleural ni neumotórax. Pericardio sin alteraciones. Corazón de tamaño normal. Grandes vasos mediastínicos de trayecto y calibre normales. La adenopatía hiliar izquierda de mayor tamaño comparativo, no presenta cambios significativos, mide 8 mm en el eje corto. No se observan linfonodos mediastínicos aumentados de tamaño. Imagen esclerótica en el cuerpo vertebral T9, inespecífica y sin cambios. Lesión focal en el cuerpo vertebral T12 con aspecto de un implantes secundarios, sin cambios significativos. El resto del esqueleto torácico sin lesiones traumáticas infiltrativas evidentes. Reservorio de quimioterapia en la región supraclavicular derecha, sin cambios de posición.

Impresión:
Nódulos pulmonares de mayor tamaño que en estudio previo. Adenopatías hiliares izquierdas sin cambios Lesión focal del cuerpo vertebral de T12 con aspecto de un implante secundario, sin cambios significativos.